Informe de TC de tórax
Descripción de hallazgos: Se obtuvo adecuada representación del tronco y las ramas de la arteria pulmonar mediante la inyección de medio de contraste yodado endovenoso. Tronco de la arteria pulmonar es de calibre normal y que no se demuestra defectos de llene hasta el nivel segmentario. Hay acentuado artefacto de movimiento respiratorio, que limita la valoración. Árbol traqueo bronquial principal permeable. Han diminuido significativamente las opacidades de relleno alveolar visibles en estudio previo (tomografía computada del 28 de enero), y que actualmente se ven representadas por focos tenues de aumento de la densidad en vidrio esmerilado de distribución peri bronquial, en ambos lóbulos superiores. Atelectasia pasiva de segmentos basales de ambos lóbulos inferiores. Derrame pleural bilateral de leve cuantía, si bien mayor que en el estudio previo, alcanzando un espesor de 15 mm a derecha y aproximadamente 10 mm a izquierda. A izquierda persiste un área bi convexa de derrame encapsulado a nivel peri aórtico bajo, con realce de las paredes. Aorta torácica de calibre normal. Esófago torácico con una sonda en su interior, lo cual tiene el extremo distal dirigido hacia el abdomen. Derrame pericárdico laminar.
Impresión: Sin evidencias de tromboembolismo pulmonar actual. Atelectasia pasiva de ambos lóbulos inferiores. Derrame pleural bilateral que ha aumentado respecto a examen previo, con área encapsulada a nivel peri aórtico izquierdo. Han disminuido las opacidades pulmonares.